TC de tórax

Descripción de hallazgos:
Árbol traqueo-bronquial principal permeable. Opacidad focal en vidrio esmerilado en el segmento basal posterior del LII, de contornos difusos que mide aproximadamente hace 15 mm en su diámetro mayor. No se observan imágenes de condensación ni nódulos sospechosos mayores de 4 mm. Superficies pleurales y pericardio sin alteraciones. Corazón de tamaño normal. Grandes vasos mediastínicos de trayecto y calibre normales. No se observan linfonodos mediastínicos aumentados de tamaño. Signos de espondilosis dorsal. No se observan en el esqueleto óseo torácico lesiones traumáticas ni infiltrativas evidentes.

Impresión diagnóstica:
Opacidad focal en vidrio esmerilado en el LII que puede estar en el contexto de cuadro inflamatorio. Por antecedentes se sugiere controlar en 3 meses.